Hallazgos: Tráquea y bronquios principales permeables. Algunos bronquios segmentarios y subsegmentarios presentan contenido en forma bilateral. Tubo traqueal a 30 mm de la carina. Focos de condensación bilaterales en lóbulos superiores e inferiores de distribución dependiente. En los aspectos anteriores de ambos campos pulmonares se observan focos de condensación parcheados asociados a opacidades nodulares en vidrio esmerilado. No se observa derrame pleural ni neumotórax. Corazón de tamaño normal. Pericardio fino. Grandes vasos mediastínicos de calibre y trayecto conservados. No se observan linfonodos mediastínicos aumentado de tamaño. Esqueleto torácico sin lesiones de aspecto agresivo.
Impresión: Focos de condensación bilterales